TC DE TÓRAX
HALLAZGOS: Árbol traqueo bronquial principal permeable. Pequeño foco de relleno alveolar en el lóbulo superior derecho. Extensa atelectasia pasiva de ambos lóbulos inferiores. Moderado derrame pleural bilateral, mayor a izquierda, sin realce de las hojas pleurales. Corazón de tamaño normal. No se observa derrame pericárdico. Grandes vasos mediastínicos de trayecto y calibre normales. Ateromatosis cálcica en aorta descendente. Adenopatía mediastínica paratraqueal superior derecha de 12 mm. Linfonodo paracardíaco derecho de 8 mm. Engrosamiento difuso de la pared del esófago torácico. Esqueleto torácico sin lesiones traumáticas ni infiltrativas. Desarrollo de tejido glandular mamario bilateral.
IMPRESIÓN: Pequeño foco de relleno alveolar en el lóbulo superior derecho que puede estar en contexto inflamatorio infeccioso. Moderado derrame pleural bilateral, mayor a izquierda. Extensa atelectasia de ambos lóbulos inferiores. Adenopatía mediastínica paratraqueal derecha. Engrosamiento difuso de la pared del esófago de aspecto inflamatorio. Ateromatosis aórtica.